DESCRIPCIÓN DE HALLAZGOS:
Tráquea y bronquios principales permeables, dilatados, de pared engrosada. Bronquiolectasias bilaterales, algunas con impactación mucosa en el pulmón derecho. Las cavidades con micetomas presentan similares características a estudio previo, con discreta disminución de tamaño de los nódulos intracavitarios, a excepción de la lesión del segmento anterior del lóbulo superior izquierdo, que impresiona de tamaño levemente aumentado. Múltiples focos de condensación y nódulos centrolobulillares algunos con distribución en árbol en brote en lóbulos inferiores, mayores a derecha. También hay pequeños focos de relleno alveolar periféricos en el lóbulo medio. No se observa derrame pleura ni neumotórax. Vasos mediastínicos de calibre y trayecto normal. El tronco de la arteria pulmonar mide 25 mm. Ateromatosis aórtica calcificada. Corazón de tamaño normal. Calcificaciones coronarias. No se observa derrame pericárdico. Esófago torácico dilatado. No se identifica linfonodos mediastínicos aumentados de tamaño. Incurvación escoliótica dorsolumbar. Espondilosis dorsal. No se observan lesiones óseas de aspecto agresivo. I

IMPRESIÓN:
Focos de condensación y nódulos centrolobulillares bibasales, de predominio derecho, de aspecto inflamatorio infeccioso. Micetomas bilaterales, la mayoría de leve menor tamaño. Resto del estudio sin cambios significativos..